Tomografía computada de tórax

Hallazgos:
Examen técnicamente adecuado, con buena opacificación de la arteria pulmonar y sus ramas. No se observan defectos de llene en el árbol arterial pulmonar compatibles con trombos. Tronco de la arteria pulmonar de calibre normal, mide 27 mm de diámetro. Cámaras cardiacas de tamaño conservado, con relación VD/VI < 1. Grandes vasos mediastínicos permeables, de calibre normal. No se observan linfonodos mediastínicos aumentados de tamaño. Superficies pleurales y pericardio sin alteraciones. Vía aérea principal permeable. No se observa imágenes de condensación. Bandas atelectásicas basales bilaterales. Nódulo subsólido de 4 mm en el segmento anterior del LSI (imagen 101), de morfología triangular y que puede corresponder linfonodo intrapulmonar. Esqueleto torácico sin lesiones traumáticas ni destructivas. Desviación escoliótica de la columna dorsal. Tiroides de tamaño aumentado, con discreta extensión intratorácica del lóbulo izquierdo.

Impresión diagnóstica:
Examen sin evidencia de tromboembolismo pulmonar. Bocio.